Hallazgos:
Árbol tráqueo-bronquial principal permeable. Grandes vasos mediastínicos de trayecto y calibre normal. Pulmones sin sombras de condensación ni nódulos. No se observa derrame pleural. No se observa linfonodos mediastínicos aumentados de tamaño. Corazón de tamaño normal. Ateromatosis aórtica y de arterias coronarias. Fracturas por aplastamiento de T11 y T12.

Impresión:
Examen sin evidencias de diseminación secundarias intratorácica.